HALLAZGOS:
Examen con artefactos de movimiento durante toda la adquisición. Se logra adecuado contraste a nivel de arteria pulmonar y ramas segmentarias. No se observan defectos de llene sugerentes de trombos. Arteria pulmonar a nivel de la bifurcación de calibre aumentado, mide 35 mm. Aumento de tamaño del VD. La relación VD/VI es mayor a 1. Árbol tráqueo-bronquial principal permeable. Grandes vasos mediastínicos de trayecto normal. Extenso compromiso pulmonar secundario a fibrosis, con compromiso cortical y gradiente ápico-basal, con extensas áreas de panalización y aumento del reticulado hacia las bases, simétrico. Se observa una importante progresión al comparar con estudio previo disponible del año 2010. Pequeño foco de vidrio esmerilado en el LSD, posiblemente inflamatorio. No se observan focos de condensación ni derrame pleural. Linfonodos mediastínicos aumentados de tamaño hasta 12 mm. Nódulo tiroídeo izquierdo de 10 mm.

IMPRESIÓN:
Examen sin evidencias de tromboembolismo pulmonar. Enfermedad pulmonar intersticial difusa compatible con UIP. Aumento de calibre de la arteria pulmonar y signos de sobrecarga ventricular derecha. Nódulo tiroídeo izquierdo.